HALLAZGOS: Árbol traqueo bronquial principal permeable. Parénquima pulmonar de estructura conservada, sin focos de condensación ni nódulos mayores a 3 mm. Superficies pleurales sin alteraciones. Grandes vasos mediastínicos de calibre normal. Calcificaciones parietales aórticas. Corazón de tamaño normal. Pericardio sin alteraciones. Linfonodo paricardiaco de 7mm, sin cambios con estudio anterior. No se observan lesiones óseas.
IMPRESIÓN: Linfonodo paracardiaco sin cambios con examen previo.